Hallazgos: Vía aérea principal permeable, con algunas secreciones en el lumen de la tráquea. No se observa condensaciones ni nódulos de carácter sospechoso. Bandas atelectásicas en lóbulo medio y lóbulos inferiores. Leve enfisema pulmonar paraseptal. No se observa derrame pleural ni neumotórax. Grandes vasos mediastínicos de calibre conservado, calcificaciones parietales aórticas. Corazón de tamaño normal. Calcificaciones coronarias. No se observa derrame pericárdico. No se observa lesiones óseas traumáticas ni destructivas en el esqueleto torácico. No se identifican adenopatías Disminución difusa de la densidad hepática, compatible con esteatosis. Pequeña imagen focal hepática hipodensa de 9 mm en el segmento VIII, posiblemente quiste.
Impresión: Ateromatosis aortocoronaria. Leve enfisema pulmonar. Bandas atelectásicas bilaterales. Esteatosis hepática difusa.